DESCRIPCIÓN DE HALLAZGOS: Árbol traqueo-bronquial principal permeable. Bronquiectasias cilíndricas basales derechas. Atelectasias subsegmentarias bibasales. Aumento de grosor del insterticio peribroncovascular y periférico. Vidrio esmerilado difuso de predominio peribroncovascular, con leve mosaico. Opacidades reticulares finas de predominio basal y periférico asociado a bronquiectasias por tracción, sin panal. Superficies pleurales y pericardio sin alteraciones. Corazón de tamaño normal. Grandes vasos mediastínicos de trayecto y calibre normales. Leve ateromatosis aortica calcificada. Numerosos linfonodos mediastínicos no confluentes, uno de ellos en ubicación paratraqueal derecha alcanza 10 mm. Fracturas costales de arcos anteriores a derecha parcialmente consolidadas.
IMPRESIÓN: Signos de edema pulmonar intersticial. Enfermedad pulmonar intersticial con elementos de fibrosis. Adenopatías mediastínicas.